TOMOGRAFÍA COMPUTADA DE TÓRAX
HALLAZGOS: Vía aérea principal permeable. Opacidades en vidrio esmerilado confluentes pulmonares bilaterales perihiliares, asociadas a engrosamiento septal y del intersticio axial, algo mayor a derecha. Atelectasias bibasales y pequeños focos de relleno alveolar periféricos en língula y lóbulos inferiores. Opacidad nodular focal de 14 mm en el segmento medial del lóbulo medio. Derrame pleural bilateral moderado, con densidad de agua, sin signos de loculación. Grandes vasos mediastínicos de calibre conservado. Corazón aumentado de tamaño a expensas de crecimiento de VI. Leve derrame pericárdico. Catéter central derecho con extremo distal en vena cava superior. Linfonodos mediastínicos de tamaño normal. Esqueleto torácico sin lesiones destructivas.
IMPRESIÓN: Compromiso pulmonar bilateral compatible con edema pulmonar. Opacidad nodular focal del lóbulo medio. Pequeños focos de relleno alveolar periféricos bilaterales, inespecíficos. Derrame pleural bilateral moderado. Cardiomegalia y leve derrame pericárdico.